Descripción de hallazgos:
Traquea y bronquios permeables. El nódulo pulmonar ubicado en el segmento superior del lóbulo inferior izquierdo no presenta variaciones, mide 1 cm. El nódulo del segmento anterior del lóbulo superior ya no se observa. Leve derrame pleural izquierdo y condensación subpleural basal posterior. Bandas lineales de aspecto atelectásico residual en el lóbulo inferior izquierdo. Se ha resecado en gran parte la gran masa mediastínica que se observaba en estudios previos. Actualmente se visualiza una imagen de partes blandas nodular en el mediastino anterior que mide 2,8 x 1,8 cm. de diámetro. Engrosamiento pericárdico de 5 mm. de espesor aproximadamente en la región apical. Corazón y grandes vasos de tamaño y configuración normal. No se observan adenopatías en el mediastino ni en las regiones hiliares. Suturas metálicas esternales. Barra de estabilización de la columna en la región inferior y resección costal inferior izquierda.

Impresión diagnóstica:
Ca de mediastino operado. Nódulo residual en el mediastino anterior. Nódulo pulmonar en el lóbulo inferior izquierdo sin cambios al comparar con estudios previos. Leve derrame y condensación basal posterior izquierda, sin variaciones significativas.